Informe de TC de tórax
Hallazgos: Tráquea permeable. Extensa masa de partes blandas hiliar derecha y mediastínica , parcialmente delimitada, mide aproximadamente 9,4 cm en su eje mayor en el plano axial, determina amputación de las estructuras broncovasculares del lóbulo superior izquierdo y disminución de calibre de los bronquios y vasos para el lóbulo medio y lóbulo inferior derecho. Además infiltra el bronquio fuente derecho a 15 mm de la carina y hacia la izquierda alcanza el nivel de la arteria pulmonar izquierda. Nódulos sólidos de 26 mm en el lóbulo superior derecho, adyacente a la masa y otras opacidades nodulares alargadas en la periferia del mismo lóbulo de hasta 14 mm. Pequeñas opacidades de relleno alveolar peribronquiolares en el lóbulo superior derecho, que pueden ser inflamatorias. Pequeños nódulos pulmonares bilaterales de hasta 4 mm (imagen 242, 265 y 157). Engrosamiento bronquial difuso a derecha y bronquiectasias cilíndricas e impactaciones mucosas, especialmente en el lóbulo inferior derecho. Extenso enfisema pulmonar paraseptal y centrolobulillar, con bulas apicales de hasta 5,7 cm. Tenue vidrio esmerilado periférico en los lóbulos inferiores. No se observa derrame pleural. Superficie pleural lisa. Conglomerado de adenopatías cervicales inferiores bilaterales, prevasculares y paratraqueales superiores e inferiores derechas, subcarinales e hiliares derechas, que determinan compresión de las venas yugular derecha y cava superior, que se encuentran permeables. Calcificaciones parietales aórticas y en arterias coronarias. Corazón de tamaño normal. Leve cantidad de líquido pericárdico. Colaterales sistémico - pulmonares, desde el arco aórtico y la aorta descendente proximal hacia el hilio derecho, de hasta 3,6 mm. Pequeña hernia hiatal por deslizamiento. Fractura no desplazada del séptimo arco costal posterior izquierdo, con alteración de la densidad ósea en relación al foco de fractura.
Impresión: Extensa masa hiliar derecha y mediastínica de aspecto neoplásico, asociada a adenopatías cervicales inferiores, mediastínicas bilaterales e hiliares derechas. Pequeños nódulos pulmonares bilaterales de naturaleza indeterminada. Severo enfisema pulmonar. Vidrio esmerilado bibasal, que puede traducir neumonía descamativa. Bronquiectasias bilaterales. Ateromatosis aortocoronaria. Leve derrame pericárdico. Fractura del séptimo arco costal posterior izquierdo, posiblemente en hueso patológico.